Informe de TC de tórax
Hallazgos: Árbol traqueo-bronquial principal permeable. No se observan imágenes de condensación ni nódulos sospechosos. Tenue enfisema centrolobulillar Atelectasia subsegmentaria en lóbulo inferior izquierdo. Aumento de atenuación en vidrio esmerilado en segmentos posteriores basales sugerentes de hipoventilación por decúbito. Leve engrosamiento pleural apical bilateral de aspecto residual. Pericardio sin alteraciones. Grandes vasos mediastínicos de trayecto y calibre normal. No se observan linfonodos mediastínicos aumentados de tamaño. Esqueleto torácico sin lesiones traumáticas ni infiltrativas evidentes. Leve espondilosis dorsal.
Impresión diagnóstica: Enfisema pulmonar. Examen sin evidencias de diseminación torácica de primario conocido.